Informe de TC de tórax
Hallazgos: Se logra adecuado contraste a nivel de arteria pulmonar y ramas segmentarias. Se observa reflujo de contraste hacia VCI. No se observan defectos de llenado sugerentes de trombos. Arteria pulmonar a nivel de la bifurcación aumentada de calibre, mide 36 mm. Resto de grandes vasos mediastínicos de trayecto y calibre normal. Calcificaciones parietales de aorta y troncos supraaórticos. Cámaras cardiacas de tamaño normal, sin desviación de septo y con relación VD/VI menor a 1. Árbol tráqueo-bronquial principal permeable. Pulmones bien insuflados, sin imágenes de condensación ni nódulos. Enfisema paraseptal bilateral hacia los ápices. No se observa derrame pleural. Linfonodos mediastínicos aumentados de tamaño hasta 10 mm, los mayores de ubicación paratraqueal inferior.
Impresión: Examen negativo para tromboembolismo pulmonar. Signos de hipertensión piulmonar. Enfisema pulmonar bilateral. Adenopatías mediastínicas. Ateromatosis aórtica y supraaórtica. Algunas opacidades nodulares pequeñas en apex en vidrio esmerilado, que pueden estar en contexto de bronquiolitis.